TC de tórax

Descripción de hallazgos:
Vía aérea principal permeable. Disminución de volumen del segmento apical del lóbulo superior derecho con atelectasias, nódulos calcificados y bronquiectasias, de aspecto secuelar. Bandas pleuroparenquimatosas apicales izquierdas. Atelectasias basales bilaterales. No se observan focos de condensación. Nódulo sólido en control en el segmento superior de lóbulo inferior derecho de 5 mm sin cambios (imagen 146). No han aparecido otros nódulos. Enfisema centrolobulillar en trazas. Patrón de atenuación en mosaico bilateral sin cambios respecto al estudio previo. Superficies pleurales y pericardio sin alteraciones. Grandes vasos mediastínicos de calibre conservado, discreta dilatación de arterias bronquiales. Corazón aumentado de tamaño a expensas de las aurículas. Calcificaciones coronarias y en plano valvular aórtico. No se observa linfonodos mediastínicos aumentados de tamaño. Secuelas de fracturas del 8º al 11º arcos costales izquierdos. Hernias diafragmáticas posteriores bilaterales pequeñas, sin cambios.

Impresión:
Nódulo pulmonar derecho sin cambios desde estudio del 2016, de comportamiento benigno. Enfisema pulmonar leve. Ateromatosis coronaria.